Tomografía computada de tórax
Hallazgos: Tráquea y bronquios principales permeables. Pequeñas imágenes quísticas paratraqueales superiores en el aspecto posterolateral derecho, posiblemente corresponden a traqueoceles. No se observan imágenes de condensación ni nódulos sospechosos. Finas bandas atelectásicas en lóbulo medio y lóbulo inferior izquierdo. No se observan derrame pleural. Discreta cantidad de líquido pericárdico, alcanza un grosor de 4 mm. Grandes vasos mediastínicos de calibre y trayecto conservados. Corazón de tamaño normal. No se observan adenopatías mediastínicas. Esqueleto torácico sin lesión de aspecto infiltrativo ni destructivas evidentes. Pequeño defecto herniario en el aspecto posterior del hemidiafragma derecho, con mínima protrusión de tejido adiposo.
Impresión: Mínimo cantidad de líquido pericárdico.